Informe de TC de tórax

Hallazgos:
Árbol traqueo-bronquial principal permeable. No se observa imágenes de condensación. Nódulos pulmonares bilaterales estables en número y tamaño. No han aparecido nuevos nódulos. . Han aparecido tenues densidades en vidrio esmerilado centrolobulillares en los segmentos basal posterior y basal lateral del lóbulo inferior derecho. Superficies pleurales y pericardio sin alteraciones. Corazón de tamaño normal. Grandes vasos mediastínicos de calibre y trayecto conservado. Estenosis del tronco venoso braquiocefalico izquierdo de la vena yugular interna izquierda, como signos de trombosis crónica. No se observa linfonodos mediastínicos aumentado de tamaño. No se identifica lesiones óseas infiltrativas ni destructivas. Tiroides aumentada de tamaño con nódulos bilaterales hipodensos y heterogéneos de hasta 15 mm. Pequeñas calcificaciones mamarias izquierdas.

Impresión diagnóstica:
Nódulos pulmonares bilaterales estables en número y tamaño. Opacidades en vidrio esmerilado en el lóbulo inferior derecho, posiblemente de origen inflamatorio. Bocio nodular.